Informe de TC de tórax
Hallazgos: Vía aérea principal permeable. No se observa focos de condensación. Tres pequeños nodulillos pulmonares menores de 2 mm a derecha, sin cambios desde 2014. No se observa nódulos pulmonares mayores de 4 mm. Pequeño nódulo completamente calcificado de 2 mm en el lóbulo inferior derecho, benigno. No se observa derrame pleural. Superficies pleurales lisas. Grandes vasos mediastínicos permeables y de calibre conservado, con placas de ateroma parietales aórticas. Aumento de tamaño de la aurícula izquierda. Calcificaciones en arterias coronarias. No se observa derrame pericárdico. Linfonodos mediastínicos de tamaño conservado. Reservorio subcutáneo pectoral derecho con catéter con extremo distal en aurícula derecha. Esqueleto torácico sin lesiones infiltrativas.
Impresión diagnóstica: Sin evidencias de diseminación de enfermedad de base y sin cambios significativos. Ateromatosis aortocoronaria. Cardiomegalia leve.